HALLAZGOS: Árbol tráqueo bronquial principal permeable. Pulmones sin focos de condensación. Persisten algunas atelectasias subsegmentarias basales bilaterales menos que estudio previo. Han aparecido algunos nódulos pulmonares sólidos bilaterales de distribución aleatoria, de hasta 4 mm, este último ubicado en el LII en el segmento basal posterior (imagen 196). No se observa derrame pleural ni neumotórax. Pericardio sin alteraciones. Corazón de tamaño normal. Grandes vasos mediastínicos de trayecto y calibre conservados. Catéter de quimioterapia con reservorio en la región pectoral derecha y con extremo distal en aurícula derecha. No se observa linfonodos mediastínicos ni hiliares aumentados de tamaño. No se observa lesiones óseas traumáticas ni infiltrativas en el esqueleto torácico.
IMPRESIÓN: Nódulos pulmonares bilaterales de naturaleza indeterminada, no presentes en examen previo.